Tomografía computada de tórax
Hallazgos: Artefacto de movimiento respiratorio y adquisición en espiración. Tráquea y bronquios principales permeables, con secreciones mucosas traqueales. Obstrucción del bronquio para el lóbulo inferior derecho por secreciones. Han aumentado las atelectasias a derecha, comprometiendo todo el lóbulo inferior y parte del lóbulo medio. Atelectasia parcial basal izquierda sin cambios. No se observa focos de condensación. Engrosamiento septal liso bilateral y leve del intersticio axial. Ha aumentado el derrame pleural de forma bilateral, siendo severo a derecha y leve a izquierda. Adenopatía subaórtica de 10 mm. Sonda enteral avanzada a abdomen. Catéter yugular derecho con extremo distal en vena cava superior derecha. Resto del examen sin cambios significativos.
Impresión: Signos de edema pulmonar. Aumento del derrame pleural bilateral, siendo severo a derecha y leve a izquierda. Han aumentado las atelectasias, actualmente comprometen lóbulo inferior derecho, lóbulo medio y segmentos basales izquierdos.